Informe de TC de tórax

Hallazgos:
Adecuado contraste de arteria pulmonar y ramas segmentarias. No se observan defectos de llene sugerentes de trombos. Arteria pulmonar de calibre normal. Cámaras cardiacas de tamaño normal, sin desviación de septo y con relación VD/VI menor a 1. Aorta permeable y de calibre normal. Árbol tráqueo-bronquial principal permeable. Pequeño foco de condensación periférico lingular superior con broncograma aéreo. Fenómenos atelectásicos en lóbulos inferiores. No se observan nódulos sospechosos. No se observa derrame pleural ni neumotórax. No se observa linfonodos mediastínicos aumentados de tamaño. Pequeña hernia hiatal por deslizamiento. Asimetría en tamaño renal, con riñón derecho de menor tamaño. Imagen nodular hipodensa renal derecha de 6 mm que puede corresponder a quiste.

Impresión:
Examen sin evidencias de tromboembolismo pulmonar. Pequeño foco de condensación lingular superior.